Informe de TC de tórax

Hallazgos:
Vía aérea principal permeable. Vidrio esmerilado extenso en todo los lóbulos pulmonares, de predominio periférico y en lóbulos inferiores, asociado a patrón de empedrado. Pequeño foco de condensación aislado en segmento basal lateral izquierdo. Quistes aislados de 14 y 9 mm en segmentos lateral del lóbulo inferior izquierdo y língula, respectivamente. El de mayor tamaño con tabique fino. No observo nódulos sospechosos. No se identifica derrame pleural ni neumotórax. Corazón levente aumentado de tamaño a expensas del ventrículo izquierdo. Sin derrame pericárdico. . Grandes vasos mediastínicos de trayecto y calibre normales. No se observan adenopatías mediastínicas. Esqueleto torácico sin lesiones de aspecto agresivo. Pequeña hernia hiatal. Diminución difusa de la atenuación del parénquima hepático. Clips metálicos en lecho vesicular.

Impresión:
Hallazgos altamente sugerentes de neumonía COVID-19. Leve cardiomegalia izquierda Esteatosis hepática. Pequeña hernia hiatal.